TC de tórax
Descripción de hallazgos: Árbol traqueo-bronquial principal permeable. Algunas bandas atelectásicas basales derechas. Se identifica un nódulo con áreas calcificadas en el segmento anterior del lóbulo superior derecho (imagen 62), mide 6 mm. además de otro nódulo calcificado de 3 mm en el segmento medial del lóbulo medio. En el lado izquierdo se observan dos pequeñas malformaciones arteriovenosas, con vasos tortuosos con diámetros no mayores de 2 mm. Superficies pleurales y pericardio sin alteraciones. Corazón de tamaño normal. Grandes vasos mediastínicos de trayecto y calibre normales. Dilatación de arteria bronquial izquierda de hasta 3 mm. Algunos linfonodos prominentes de hasta 9 mm paratraqueales inferiores derechos e izquierdos. Inespecíficos. Linfonodos calcificados en hilio izquierdo. En el lóbulo tiroídeo derecho se identifica un nódulo hipovascular de 18 mm de diámetro mayor. Esqueleto torácico sin lesiones traumáticas ni infiltrativas evidentes. Espondilosis dorsal.
Impresión: Sin hallazgos sugerentes de diseminación secundaria. Pequeñas malformaciones arteriovenosas izquierdas. Nódulo tiroídeo derecho.